TC de tórax

Descripción de hallazgos:
Vía aérea principal permeable. Moderado engrosamiento de las paredes bronquiales de los lóbulos inferiores. Imagen aérea de 3 mm paratraqueal superior derecha. Foco de condensación en el lóbulo inferior izquierdo de aproximadamente 50 mm en su diámetro mayor, de contornos mal definidos, con imágenes de broncograma aéreo, con un área central de menor densidad tras la administración de medio de contraste, que en comparación con cortes torácicos de TC de abdomen del 11.05.2013 ha aumentado significativamente de tamaño. Han aparecido opacidades de relleno alveolar en la periferia de ambos lóbulos inferiores, con patrón perilobulillar en algunas zonas. Condensaciones pulmonares nodulares bilaterales de distribución subpleural y peribroncovasculares de 13 mm. No se observa derrame pleural ni neumotórax. Grandes vasos mediastínicos de trayecto y calibre normales. Corazón de tamaño normal. No se observa linfonodos mediastínicos mayores de 10 mm.

Impresión diagnóstica:
Enfermedad pulmonar multifocal, con lesiones de aspecto nodular. Si bien las alteraciones pueden corresponder a compromiso infeccioso mutifocal, considerar vasculitis en los diagnósticos diferenciales.